Tomografía computada de tórax

Antecedentes clínicos de Ca de mama en control. Se dispone de tomografía computada del 15 de diciembre del 2017 para comparar. Hallazgos. Tráquea y bronquios permeables. Banda fibroretractiles en los segmentos apical y anterior del lóbulo superior derecho, probablemente actínicas. Focos parcheados en vidrio esmerilado en lóbulo inferior derecho y en menor medida en el LM, no visibles en estudio previo. No se han agregado lesiones nodulares pulmonares ni áreas de condensación. Dos pequeños nódulos de 3 mm en segmento basal lateral del lóbulo inferior izquierdo y superior del lóbulo inferior derecho, sin cambios. No se ha agregado derrame pleural. Corazón de tamaño normal. Arteria pulmonar de calibre conservado. Aorta de calibre normal. No se han agregado adenopatías en mediastino. Se ha instalado expansores mamarios bilaterales. No se ha agregado lesiones óseas.

Impresión diagnóstica:
Pequeños nódulos pulmonares naturaleza indeterminada, sin cambios. Aparición de focos de vidrio esmerilado pulmonares derechos, pudieran ser de origen inflamatorio.